TOMOGRAFÍA COMPUTADA DE TÓRAX

HALLAZGOS:
Árbol tráqueo bronquial principal permeables. Leve engrosamiento bronquial. Derrame pleural bilateral moderado, sin signos de tabicación. No se observan realce pleural con el uso de contraste. Atelectasias subsegmentarias en el lóbulo medio, segmentos basal de lóbulos inferiores, en el segmento ápico posterior y lingulares. Leve engrosamiento de las cisuras. No se observan focos de condensación ni nódulos mayores a 4 mm. Corazón no aumentado de tamaño. Válvula protésica aórtica bien situada. Inmediatamente superior a la válvula y adyacente al nacimiento de la CD se observa un pseudoaneurisma de 19 x 12 mm. La aorta protésica se observa rodeada de líquido, que se impregna de contraste en la periferia y presenta algunas burbujas de gas en la región inferior. Anastomosis aórtica superior sin signos de filtración. Moderado derrame pericárdico que se distribuye principalmente hacia la región posterior, sin realce significativo de las hojas pericárdicas. Tronco de la arteria pulmonar mide 31 mm de diámetro. Aorta ascendente mide 33 mm en el mismo plano. Ateromatosis a nivel de la aorta descendente anterior. Tortuosidad de la aorta descendente. No se observa lesiones óseas traumáticas ni infiltrativas. No se observa linfonodos mediastínicos aumentados de tamaño. Asas de estenortomía continua bien alineadas. No se observan signos de dehiscencia de sutura. Pequeña cantidad líquido en relación al manubrio esternal, sin captación del contraste.

IMPRESIÓN DIAGNÓSTICA:
Pseudoaneurisma adyacente a la prótesis valvular aórtica. Líquido protésico, con signos inflamatorios adyacentes y algunas burbujas de gas en su espesor, que con mayor probabilidad corresponde a un compromiso infeccioso. Moderado derrame pleural bilateral y algunos signos de edema. Atelectasia en los lóbulos inferiores asociado al derrame. Cardiomegalia. Moderado derrame pericardico.